Tomografía computada de tórax

Hallazgos:
Árbol traqueo-bronquial principal permeable. Enfisema pulmonar paraseptal y centrolobulillar sin variaciones. Persisten los múltiples pequeños nódulos pulmonares distribuidos principalmente en ambos lóbulos superiores , sin cambios. Los nódulos de mayor tamaño (segmento apical del LSD y superior del LID) tampoco presentan cambios. Superficies pleurales y pericardio sin alteraciones. Corazón de tamaño normal. Grandes vasos mediastínicos de trayecto y calibre normales. Persisten los linfonodos mediastínicos e hiliares aumentados de tamaño, algunos calcificados, sin cambios. Fracturas costales derechas de aspecto antiguo. Espondilosis dorsal.

Impresión:
Nódulos pulmonares y adenopatías mediastínicas e hiliares compatibles con silicosis, sin cambios al comparar con estudio previo. Moderado enfisema pulmonar.